INFORME DE TC DE TÓRAX

HALLAZGOS:
Examen técnicamente adecuado con buena opacificación de la arteria pulmonar y sus ramas. No se observan defectos de llene en el árbol arterial pulmonar compatibles con trombos. Tronco de la arteria pulmonar de 18 mm de diámetro. Cámaras cardíacas de tamaño conservado, con relación VD/VI menor a uno. Grandes vasos mediastínicos sin alteraciones. Placas de ateroma parcialmente calcificadas aórticas y de ramas supraaórticas. No se observa linfonodos mediastínicos aumentados de tamaño. Superficies pleurales y pericardio sin alteraciones. Arbol traqueobronquial principal permeables. Pulmones adecuadamente insuflados, sin imágenes de condensación ni nódulos. Cambios degenerativos de columna dorsal. Esqueleto torácico sin lesiones agresivas.

IMPRESIÓN DIAGNÓSTICA:
Examen sin evidencias de tromboembolismo pulmonar. Leve ateromatosis cálcica aórtica y ramas supraaórticas.